INFORME DE TC DE TÓRAX
HALLAZGOS: Vía aérea principal permeable, con secreciones traqueales distales y en el bronquio principal izquierdo. Mínima dilatación bronquial cilíndrica en los lóbulos inferiores. Leve enfisema paraseptal y trazas de enfisema centroacinar. No se observa focos de condensación ni nódulos sospechosos. Nódulos cisurales y subpleurales bilaterales de hasta 7 mm, de similar tamaño, compatibles con linfonodos intrapulmonares. Atelectasias segmentarias basales de los lóbulos inferiores. Derrame pleural laminar izquierdo. Corazón de tamaño normal. Ateromatosis coronaria. Bypass aortocoronarios (3) permeables. Calcificación valvular aórtica. Leve cantidad de líquido pericárdico y en el mediastino, en contexto postquirúrgico, no se observa colecciones mediastínicas ni neumomediastino. Dilatación de la aorta torácica descendente hasta 34 mm. Restantes grandes vasos mediastínicos permeables y de calibre normal. Imagen lineal hipodensa en rama segmentaria pulmonar basal anteromedial del lóbulo inferior izquierdo, de aspecto artefactual. Extensa ateromatosis aórtica y de vasos supraaórticos, con placas ulceradas en la porción descendente. No han aparecido lesiones óseas de aspecto agresivo. Alambres de esternotomía continuos, bien alineados, asociado a discreto aumento de densidad y aisladas burbujas de gas del tejido adiposo subcutáneo pre y paraesternal,sin colecciones. No se observa dehiscencia ni focos de osteólisis esternal.
IMPRESIÓN: Cambios mediastínicos y de la pared torácica post bypass coronario, sin colecciones. Derrame pleural laminar izquierdo. Ateromatosis aortocoronaria y supraaórtica, con placas ulceradas en la aorta torácica descendente. Dilatación de aorta descendente. Esclerosis valvular aórtica. Enfisema pulmonar.